TC de tórax
Descripción de hallazgos: Pulmones regularmente insuflados. Examen vascular arterial técnicamente adecuado. Aorta torácica de calibre y trayecto conservados en todos sus segmentos, sin flap de disección, aneurismas ni estenosis. Escasas placas de ateroma parcialmente calcificadas en todo su trayecto intratorácico. En la arteria pulmonar y sus ramas no presentan defectos de llene compatibles con trombos a nivel de ramas principales ni segmentarias. Tronco de la arteria pulmonar de 25 mm de diámetro. Corazón aumentado de tamaño de forma global principalmente a expensas de ambas aurículas y del VD, con una relación VD/VI mayor a 1. Linfonodos mediastínicos de tamaño normal, algunos parcialmente calcificados. Superficies pleurales y pericardio sin alteraciones. Árbol traqueo-bronquial principal permeable. Bronquiectasias saculares en bilaterales, principalmente en el segmento ápico posterior y anterior del lóbulo superior izquierdo, en el segmento apical del lóbulo superior derecho y en el segmento superior del lóbulo inferior derecho. En el lóbulo superior derecho se observa densidad tubular que puede corresponder a bronquiectasia con contenido. Linfonodo intracisural derecho de 7 mm (imagen 119). Algunos fenómenos hipoventilatorios pulmonares bilaterales, caracterizados por áreas parcheadas de vidrio esmerilado. Pulmones sin imágenes de condensación. Esqueleto torácico sin lesiones traumáticas. .
Impresión diagnóstica: Cardiomegalia severa, principalmente biauricular y del VD. Signos de sobrecarga derecha. Bronquiectasias bilaterales. Ateromatosis aórtica.